Hallazgos: Árbol tráqueo-bronquial principal permeable. Parénquima pulmonar sin imágenes de condensación ni nódulos de aspecto sospechoso. Pequeño nódulo calcificado de 2 mm en el segmento posterior lateral del lóbulo medio, benigno. Banda parenquimatosa en la región apical derecha de aspecto residual, sin cambios. Corazón de tamaño normal. No se observa derrame pericárdico. Grandes vasos mediastínicos son de trayecto y calibre conservado. Actualmente se observa opacificación de la vena yugular interna derecha. Pequeñas imágenes hipodensas tiroideas. Esqueleto torácico sin evidencias de lesión ósea destructiva. Reservorio pectoral derecho, con extremo distal a nivel de la VCS.
Impresión: Examen sin evidencias de diseminación intratorácica de primario conocido.